Informe de TC de tórax
Descripción de hallazgos: Árbol traqueo-bronquial principal permeable. Se han resuleto las áreas de atenuación en vidrio esmerilado de língula. Persiste retículo intralobulillar peribroncovascular, en ambos lobulos inferiores; asociado a bronquiolectasias por tracción y disminución de volumen. No se observa panalización. Nódulo alargado de 8 mm en su eje mayor, con aspecto de linfonodo intrapulmonar (Imagen 140), sin cambios. Enfisema paraseptal bilateral leve, sin cambios. Corazón de tamaño normal. No se observa derrame pericárdico. Grandes vasos mediastínicos permeables. Ateromatosis aortica y coronaria leve. Persisten algunas adenopatías subcarinales e hiliar derecha de hasta 11 mm. Esqueleto torácico sin lesiones traumáticas ni infiltrativas evidentes, con cambios degenerativos multisegmentarios.
Impresión: Enfermedad pulmonar difusa fibrosante (la serie de examenes sugiere evolución de OP a NSIP fibrosa). Puede estar en contexto de daño secundario a fármaco. Adenopatías mediastínicas e hiliar derecha persistentes Enfisema pulmonar leve. Ateromatosis aorto-coronaria.